Informe de TC de tórax
Hallazgos: Árbol traqueo bronquial principal permeable. Pulmones adecuadamente insuflados, sin imágenes de condensación. Nódulo solido pulmonar de 4mm en segmento basal posterior del lóbulo inferior derecho (imagen 177). No se observa derrame pleural ni neumotórax. Aorta y arterias pulmonares de trayecto y calibre normales. Interrupción de la vena cava inferior con continuación en la vena ácigos (variante anatómica). No se observa linfonodos mediastínicos aumentados de tamaño. Corazón de tamaño normal. Cambios degenerativos en columna dorsal.
Impresión diagnóstica: Nódulo pulmonar solido de 4mm en lóbulo inferior derecho, de naturaleza indeterminada. No requiere control si no existen factores de riesgo